TC DE TÓRAX

DESCRIPCIÓN DE HALLAZGOS:
Tráquea y bronquios principales permeables. No se observa bronquiectasias. En el parénquima pulmonar no se observa nódulos ni masas pulmonares, salvo un nódulo calcificado en el segmento superior del lóbulo inferior izquierdo, de aspecto compatible con granuloma calcificado. Leve enfisema, de distribución centrolobulillar y en lóbulos superiores. No observo derrame pleural. Las estructuras mediastínicas son de calibre normal. Corazón de tamaño normal. Pequeño foco hipodenso del segmento apical de la pared septal posiblemente correspondiente a una lesión isquémica. No observo adenopatías mediastínicas. El esófago torácico presenta un divertículo lateral izquierdo, en su tercio superior.

IMPRESIÓN:
Sin evidencias de lesión neoplásica primaria torácica. Mínimo enfisema pulmonar. Divertículo esofágico alto.